TC de tórax
Antecedentes: Neoplasia de colon etapa III.
Descripción de hallazgos: Tráquea y bronquios permeables. No se observan focos de condensación o nódulos mayores de 3 mm. Granuloma calcificado en el pulmón derecho. No se observa derrame pleural. Aorta torácica y arteria pulmonar de calibre conservado. Corazón de tamaño normal. No se observan adenopatías hiliares o mediastínicas. Linfonodos cervicales inferiores y axilares normales. Pequeño nódulo tiroideo izquierdo menor de 10 mm. Estructura ósea sin lesiones destructivas o infiltrativas.
Impresión: Examen sin hallazgos sugerentes de diseminación en el tórax.